INFORME DE TC DE TÓRAX

DESCRIPCIÓN DE HALLAZGOS:
Examen técnicamente adecuado, con buena opacificación de la arteria pulmonar y sus ramas. Defectos de llene centrales en las ramas para el segmento superior del LID, y en las ramas para el segmento apicoposterior del LSI, compatibles con trombos. Tronco de la arteria pulmonar levemente dilatado, mide 32 mm de diámetro. Cámaras cardiacas de tamaño conservado, con relación VD/VI < 1. Restantes vasos mediastínicos de calibre normal. Pequeñas placas ateromatosas calcificadas en arco aórtico y subclavia derecha. No se observan linfonodos mediastínicos aumentados de tamaño. Superficies pleurales y pericardio sin alteraciones. Árbol traqueo-bronquial principal permeable. Pulmones adecuadamente insuflados, sin imágenes de condensación ni nódulos sospechosos. Esqueleto torácico sin lesiones traumáticas ni infiltrativas evidentes. Enfisema de partes blandas de la región paravertebral dorsal baja y neumorraquis al mismo nivel. Incidentalmente se observa un nódulo suprarrenal derecho de 16 mm, cambios postquirúrgicos de pancreatectomía parcial y esplenectomía, y clips quirúrgicos en lecho vesicular.

IMPRESIÓN:
Tromboembolismo pulmonar subsegmentario bilateral, asociado a leve dilatación del tronco de la arteria pulmonar, sin sobrecarga de cámaras cardiacas. Nódulo suprarrenal derecho, de naturaleza indeterminada. Enfisema de partes blandas de la región paravertebral dorsal baja y neumorraquis al mismo nivel. Correlacionar con antecedentes clínicos.